TOMOGRAFÍA COMPUTADA DE TÓRAX
DESCRIPCIÓN DE HALLAZGOS: Tráquea y bronquios principales permeables. Alteración pulmonar difusa, caracterizada por opacidad reticular fina intralobulillar de distribución periferica y predominio en lóbulos inferiores. Escasas bronquiectasias por tracción basal medial del lóbulo inferior derecho. Ausencia de panalización como hallazgo tomográfico predominante. También hay algunos granulomas calcificados en lóbulo inferior izquierdo. Nódulo cisural derecho de 4 mm.
IMPRESIÓN: Enfermedad pulmonar difusa con patrón de posible UIP. Granuloma calcificado en lóbulo inferior izquierdo.